Tomografía computada de tórax

Hallazgos:
Aorta torácica de calibre y trayecto conservados en todos sus segmentos. Segmento Medida (mm) Anillo valvular aórtico 23 x 18 Porción sinusal 30 x 29 Unión sino-tubular 25 x 25 Aorta ascendente proximal 29 x 28 Aorta ascendente distal 27 x31 Arco aórtico transverso 26 x 26 Arco aórtico distal 23 x 24 Istmo 22 x 22 Aorta descendente 24 x 24 Aorta infradiafragmática 20 x19 Aorta a la altura del tronco celíaco 18 x19 Aorta a la altura de la arteria mesentérica superior 16 x 17 Aorta a la altura de las arterias renales 14 x 15 Aorta infrarrenal 14 x14 La aorta torácica muestra mínimo ateroma caracterizado por placas parcialmente calcificadas de superficie lisa en el arco y segmento descendente, sin evidencia de trombos, hematoma mural ni disección tampoco se observan placas ulceradas. El riñón izquierdo presenta una arteria renal accesoria. Tronco de la arteria pulmonar de 18 mm de diámetro. Corazón de tamaño normal. Linfonodos mediastínicos de tamaño normal. Superficies pleurales y pericardio sin alteraciones. Árbol traqueo-bronquial principal permeable. Pulmones adecuadamente insuflados, sin imágenes de condensación. Nódulo subsólido del lóbulo medio segmento medial de 5mm. (imagen 104). Nódulo sólido cisural derecho, de 5mm, con características de linfonodo típico (imagen 107). Nódulo tiroideo izquierdo de 9mm. En cortes axiales de abdomen superior, se identifica nefrolitiasis izquierda no obstructiva de 2mm, y densidad 215 UH. Esqueleto torácico sin lesiones infiltrativas.

Impresión:
Sin evidencia de trombo aórtico actual, mínimo ateroma del arco y segmento descendente de la aorta torácica. Nódulo subsólido en el segmento medial del lóbulo medio, que se sugiere controlar en 3 meses con TC sin contraste. Nefrolitiasis izquierda no obstructiva.